TOMOGRAFÍA COMPUTADA DE TÓRAX
HALLAZGOS: Examen técnicamente adecuado, con buena opacificación de la arteria pulmonar y sus ramas. No se observan defectos de llene en el árbol arterial pulmonar compatibles con trombos. Tronco de la arteria pulmonar de 28 mm de diámetro. Cámaras cardiacas de tamaño conservado, con relación VD/VI < 1. Grandes vasos mediastínicos sin alteraciones, con calcificaciones parietales a nivel aórtico y carotídeo. Adenopatías paratraqueales superiores a derecha. Pulmones regularmente insuflados. Pulmón derecho disminuido de volumen. En el aspecto póstero medial del lóbulo superior derecho se observa una masa de partes blandas, con densidades heterogéneas, que mide 54 x 40 mm en sus diámetros anteroposterior y transverso respectivamente, identificándose engrosamiento pleural irregular hacia anterior y compromiso de tipo invasivo del quinto arco costal posterior ipsilateral, la apófisis transversa del cuerpo de T5 adyacente y parte del cuarto arco costal posterior. Se visualiza engrosamiento intersticial bibasal, mayor a derecha. Algunos signos de fibrosis subpleural y bronquiectasias por tracción a derecha. Áreas de vidrio esmerilado y mosaico de predominio a izquierda, con estructuras vasculares de calibre conservado, que pudieran corresponder a bronquiolitis. Árbol traqueo-bronquial principal permeable.
IMPRESIÓN: Examen sin evidencias de tromboembolismo pulmonar. Masa pulmonar del lóbulo superior derecho, de aspecto neoplásico, con compromiso de estructuras óseas adyacentes. Engrosamiento intersticial bibasal, mayor a derecha y algunos signos de fibrosis subpleural con bronquiectasias por tracción a derecha. Signos de compromiso de vía aérea pequeña de predominio a izquierda. Ateromatosis aórtica y carotídea.